TC de tórax
Hallazgos: Arbol traqueo-bronquial principal permeable. Banda densa en relación al segmento posterior del lóbulo inferior izquierdo asociado a algunas bronquiectasias, hallazgos sugerentes de aspecto cicatricial. No se identifican focos de condensación ni nódulos mayores a 4 mm en este estudio. Pleura y pericardio sin alteraciones. Corazón de tamaño conservado. Grandes vasos mediastínicos de trayecto y calibre conservados. El tronco de la arteria pulmonar mide 27 mm y la aorta ascendente mide 34 mm. Presencia de placas ateromatosas en relación al cayado aórtico, con algunas de ellas calcificadas. No se observan lesiones óseas destructivas en el presente estudio.
Impresión: Examen sin evidencias de compromiso infeccioso en el tórax.